Informe de TC de tórax

Descripción de hallazgos:
Árbol traqueo-bronquial principal permeable. Engrosamiento pleuropulmonar en ambos ápices pulmonares, posiblemente de origen cicatricial. Moderado enfisema paraseptal y centrolobulillar, de predominio en los lóbulos superiores. Moderado derrame pleural izquierdo con atelectasia casi completa del lóbulo inferior izquierdo y parcial de la língula. Escaso vidrio esmerilado peribroncovascular en el lóbulo inferior derecho, de caracteres inespecíficos. No se identifican focos de condensación ni neumotórax. Nódulo subsólido subpleural de 5 mm en el segmento posterior del lóbulo inferior derecho. Corazón de tamaño normal. Pericardio sin alteraciones. Placas ateromatosas calcificadas de la arterias coronarias. Grandes vasos mediastínicos de trayecto y calibre normales. Ateromatosis cálcica en la aorta y ramas supra-aórticas. Adenopatías paratraqueales derechas y subcarinales, de hasta 12 mm, algunas de ellas calcificadas Esqueleto torácico sin lesiones traumáticas ni infiltrativas evidentes. Escoliosis lumbar de convexidad a izquierda. Espondilosis dorsal. Cambios postquirúrgicos en la mama izquierda. Incidentalmente se identifica nódulo tiroideo derecho de 10 mm. Adenoma suprarrenal derecho.

Impresión:
Moderado derrame pleural izquierdo, asociado a atelectasia parcial del lóbulo inferior izquierdo y língula, que puede ser de origen neoplásico. Moderado enfisema pulmonar. Área de vidrio esmerilado peribroncovascular en el lóbulo inferior derecho, de caracteres inespecíficos. Nódulo subsólido en el lóbulo inferior derecho, de origen indeterminado. Adenopatías paratraqueales derechas y subcarinales, algunas de ellas calcificadas. Ateromatosis aórtica, supra-aórtica y coronaria. Adenoma suprarrenal derecho. Nódulo tiroideo derecho.